TOMOGRAFÍA COMPUTADA DE TÓRAX

DESCRIPCIÓN DE HALLAZGOS:
Enfisema centrolobulillar difuso, leve a moderado. En el lóbulo superior derecho, lóbulo medio, segmento anterior del lóbulo superior izquierdo y segmento posterior del lóbulo inferior izquierdo se observan bronquiectasias cilíndricas, de paredes engrosadas. En relación a las bronquiectasias del lóbulo inferior izquierdo se observan nódulos pequeños y condensación peribronquial, que sugieren cambios inflamatorios-infecciosos, asociados. No se observan nódulos pulmonares. Grandes vasos de configuración y calibre normal. Ateromatosis aórtica, de tronco supraaórticos y arterias coronarias. Corazón de tamaño normal. Linfonodos hiliares y mediastínicos sin alteraciones.

IMPRESIÓN:
Moderado enfisema pulmonar. Bronquiectasias bilaterales con cambios inflamatorios asociados en el lóbulo inferior izquierdo. Ateromatosis aórtica y de arterias coronarias.